Informe de TC de tórax

Hallazgos:
Vía aérea central permeable. Escasas secreciones traqueales inferiores y en bronquios fuentes. Enfisema paraseptal substancial y moderado enfisema centroacinar, estable. Retículo y tenue vidrio esmerilado subpleural asociado a espacios quísticos en lóbulos inferiores y aspecto posterior del LSD, de similar extensión respecto al previo. Nódulos sólidos de 9 mm en el segmento anteromedial del LII (imagen 308), de 6 mm apical del LSD (imagen69), 5 mm lingular inferior (imagen 250), de 4 mm apicosposterior del LSI (imagen 65), todos sin cambios. Superficies pleurales sin alteraciones. Corazón de tamaño normal. No se observa derrame pericárdico. Grandes vasos mediastínicos elongados. Dilatación de la aorta ascendente hasta 38 mm aproximadamente, estable. Arteria subclavia derecha aberrante como variante. Placas de ateromas calcificadas aórticas y supraaórticas. Reservorio de QT en subcutáneo prepectoral derecho con extremo distal del catéter en vena cava superior. Adenopatía periesofágico derecha de 11 mm no visible previamente. No se observa otras adenopatías mediastínicas. Anastomosis esógafo-yeyunal permeable ascendida al tórax. No se observa lesiones óseas de aspecto agresivo. Cambios degenerativos multisegmentarios de la columna cérvico-dorsal con leve acuñamiento anterior de cuerpos dorsales medios.

Impresión:
Ha aparecido una adenopatía periesofágica. Nódulos pulmonares bilaterales estables en número y tamaño. Moderado enfisema pulmonar y signos de neumonía intersticial descamativa. Leve dilatación de la aorta ascendente. Ateromatosis aórtica y supraaórtica.